TC DE TÓRAX

HALLAZGOS:
Tráquea y bronquios permeables. No se observan focos de condensación y se han resuelto las opacidades en vidrio esmerilado del segmento superior del lóbulo superior izquierdo. Opacidad focal con calcificaciones y retracción del parénquima adyacente peribroncovascular apical izquierda, sin cambios. Nódulos sólidos pulmonares bilaterales, varios de ellos de mayor tamaño, p.ej., un nódulo del segmento medial del lóbulo medio aumentó de 6 a 8 mm (imagen 174). Otro del segmento basal lateral del lóbulo inferior izquierdo aumentó de 7 a 8 mm (imagen 238) y aparecieron tres nódulos en relación a banda parenquimatosa del segmento basal posterior del lóbulo inferior derecho, el mayor de 8 mm (259). Nódulo sólido de 4 mm en segmento apical del LSD, sin cambios (imagen 91). Superficies pleurales lisas, no se identifica derrame pleural ni pericárdico. Grandes vasos mediastínicos de trayecto y calibre normales. Ateromatosis cálcica aortocoronaria. Corazón de tamaño normal. No identifico adenopatías mediastínicas. Esqueleto torácico sin lesiones óseas de aspecto agresivo. Cambios degenerativos de la columna dorsal.

IMPRESIÓN:
Aumento en número y tamaño de los nódulos pulmonares bilaterales. Ateromatosis aortocoronaria.